Hallazgos:
Árbol traqueo-bronquial principal permeable. No se observa imágenes de condensación. En el segmento apical de lóbulo superior derecho se observa dos nódulos periféricos de 4 mm (45 y 83). Linfonodos intrapulmonares en relación a la cisura menor. Trazas de enfisema centroacinar. Superficies pleurales y pericardio sin alteraciones. Corazón de tamaño normal. Calcificaciones de arterias coronarias. Grandes vasos de calibre y trayecto conservado. Calcificaciones aórticas y en vasos supraaórticos. No se observa adenopatías mediastínicas. Esqueleto torácico sin lesiones traumáticas ni infiltrativas.

Impresión diagnóstica:
Pequeños nódulos pulmonares apicales derechos, de naturaleza indeterminada. Ateromatosis aortocoronaria.